TC de tórax
Hallazgos: Tráquea y bronquios principales permeables. En ambos pulmones se observa un compromiso en vidrio esmerilado de distribución difusa, en algunos cortes se manifiesta como tenues nódulos centro lobulillares que predominan en los lóbulos superiores. En las regiones más inferiores este vidrio esmerilado es más confluente. En el lóbulo medio se observa una banda atelectásica. No se visualizan nódulos pulmonares. Superficies pleurales normales. Grandes vasos de configuración y calibre conservado. Ateromatosis aórtica y de arterias coronarias. Corazón de tamaño normal. Glándulas suprarrenales sin alteración. No se observa linfonodos hiliares o mediastínicos aumentados de tamaño.
Impresión diagnóstica: Signos de bronquiolitis respiratoria asociada al uso de tabaco. Banda atelectásica en el lóbulo medio. Ateromatosis aórtica y de arterias coronarias.